Informe de TC de tórax

Hallazgos:
Arbol traqueobronquial principal permeable. Vena cava superior permeable. Falta de representación de venas subclavia, yugular interna y braquiocefálica izquierdas, compatible con secuela de trombosis antigua. Resto de grandes vasos mediastínicos de calibre y trayecto normales. Nódulo pulmonar de 3 mm en el segmento anterior del LSD (imagen 75), no visible en exámenes previos. No se identifican focos de condensación No se observa derrame ni engrosamientos pleurales. No se identifican adenopatías mediastínicas. Corazón de tamaño en límite superior. No se observan lesiones óseas torácicas destructivas.

Impresión:
Nódulo pulmonar en el LSD de aparición reciente.